Tomografía computada de tórax
Hallazgos: Árbol tráqueo-bronquial principal permeable. Pulmones adecuadamente insuflados, sin imágenes de condensación ni nódulos. Superficies pleurales y pericardio sin alteraciones. Corazón de tamaño normal. Calcificaciones coronarias. Calcificaciones en el plano valvular aórtico. Grandes vasos mediastínicos de trayecto y calibre normales. Placas parietales aórticas calcificadas. No se observa linfonodos mediastínicos aumentados de tamaño. Esqueleto sin lesiones de carácter destructivo. Anastomosis esófago enteral, sin masas adyacentes. Hernias diafragmáticas posteriores, con contenido adiposo, sin signos de complicación.
Impresión: Estudio sin evidencias de diseminación secundaria en el tórax. Ateromatosis aorto-coronaria.